TOMOGRAFÍA COMPUTADA DE TÓRAX

HALLAZGOS:
Se obtiene contraste adecuado de la arteria pulmonar y sus ramas. El tronco de la arteria pulmonar se observa de calibre dentro de rangos normales (2.8 cm). No se observa defectos de llene sugerentes de trombo hasta ramas segmentarias. Aumento de tamaño de las cámaras cardíacas. Relación ventrículo derecho - ventrículo izquierdo es menor a 1. No se observa focos de condensación. No se observa derrame pleural. Algunos pequeños quistes pulmonares menores de 1 cm de diámetro. No se observa neumotórax. Abundantes placas calcificadas en las paredes aórticas.

IMPRESIÓN:
Examen negativo para tromboembolismo pulmonar.